Tomografía computada de tórax

Hallazgos:
Se obtiene contraste adecuado de la arteria pulmonar y sus ramas. El tronco de la arteria pulmonar se observa de calibre normal (2.5 cm). No se identifica defectos de llene sugerentes de trombos: Cámaras cardíacas de tamaño normal. Relación ventrículo derecho - ventrículo izquierdo menor a 1. No se observa derrame pericárdico. No se observa focos de condensación. Finas bandas atelectásicas en los lóbulos inferiores. No se observa derrame pleural.

Impresión:
Examen negativo para tromboembolismo pulmonar.